Hallazgos:
Árbol tráqueo bronquial principal permeable. Importante ascenso del hemidiafragma derecho, determinando disminución del volumen pulmonar de ese lado, asociado a atelectasia de los segmentos basales posterior y lateral. Finas bandas atelectásicas a izquierda. No se observa focos de condensación ni nódulos de carácter sospechoso. Opacidades en vidrio esmerilado periféricas en los lóbulos superiores. Leve enfisema pulmonar paraseptal. Leve derrame pleural bilateral, mayor a derecha. Pericardio sin alteraciones. Corazón de tamaño normal. Grandes vasos mediastínicos de trayecto y calibre normales. Tronco de la arteria pulmonar de 24 mm de diámetro. Placas calcificadas en el arco aórtico. Linfonodo paracardíaco derecho de 8 mm. Esqueleto sin lesiones destructivas evidentes. Vía venosa con extremo distal en vena cava superior.

Impresión diagnóstica:
Leve derrame pleural bilateral, mayor a derecha. Ateromatosis aórtica. Pequeña adenopatía paracardíaca derecha. Leve enfisema pulmonar.